TC de tórax

Hallazgos:
Árbol tráqueo-bronquial principal permeable. Grandes vasos mediastínicos de trayecto y calibre normal. Pulmones bien insuflados, sin imágenes de condensación. Nódulo de 3 mm en el segmento apicoposterior del LSI. Banda atelectásica subsegmentaria basal izquierda. No se observa derrame pleural. No se observa linfonodos mediastínicos aumentados de tamaño. Corazón de tamaño normal. Fracturas de la clavícula izquierda en su tercio medio y del arco anterior de la séptima costilla izquierda, no se identifican lesiones óseas de aspecto agresivo en relación a ellas. Hernia diafragmática posterior izquierda (de Bochdalek) conteniendo tejido adiposo.

Impresión:
Fractura del tercio medial de la clavícula y del arco anterior del quinto arco costal a izquierda. Pequeño nódulo pulmonar izquierdo de naturaleza indeterminada.